TOMOGRAFÍA COMPUTADA DE TÓRAX

DESCRIPCIÓN DE HALLAZGOS:
Árbol tráqueo-bronquial principal permeable. Grandes vasos mediastínicos de trayecto y calibre normal. Pulmones bien insuflados. En segmento lateral de lóbulo medio se observa una imagen quística de 28 x 39 mm, de pared fina espontáneamente densa, rodeada de una extensa área hipodensa y de parénquima pulmonar condensado. En segmento basal medial de LID se observa otra imagen quística de similares características, de 5 cm en el eje mayor, con una calcificación en su pared. Banda atelectásica en el lobulo inferior izquierdo. Leve a moderado derrame pleural basal derecho. No se observa linfonodos mediastínicos aumentados de tamaño. Corazón de tamaño normal. En segmento hepático VII se observa una imagen quística de contenido heterogéneo, con pared bien definida calcificada y otro de 15 mm en el lóbulo izquierdo segmento 3.

IMPRESIÓN DIAGNÓSTICA:
Imágenes compatibles con quistes hidatídicos pulmonares, el del lóbulo medio con signos de complicación. Derrame pleural basal derecho. Quiste hidatídico hepático.